TC DE TÓRAX
HALLAZGOS: Tráquea y bronquios permeables. Pequeños quistes enfisematoso en el lóbulo superior derecho de 9 mm. No se observan nódulos sospechosos. No se observan focos de condensación. Superficies pleurales normales. Grandes vasos mediastínicos de trayecto y calibre conservado. Arteriosclerosis aórtica y de troncos supra aórticos. Corazón de tamaño normal. Pericardio sin alteraciones. Linfonodos mediastínicos e hiliares de tamaño normal. No se observan lesiones óseas destructivas.
IMPRESIÓN: Examen sin hallazgos sugerentes de diseminación secundaria en el tórax.